TC de tórax

Hallazgos:
Árbol traqueo bronquial principal permeable. Pulmones adecuadamente insuflados, sin imágenes de condensación. Múltiples nódulos pulmonares ovalados y triangulares de ubicación subpleural e inferiores a 5 mm , a derecha img: 95,101, 112, 116, 124. a izquierda img 95, 106, 114, 124. Superficies pleurales y pericardio sin alteraciones. Silueta cardiaca de tamaño normal. Ateromatosis coronaria. Grandes vasos mediastinicos de calibre y trayecto normales. Ateromatosis cálcica de la aorta. Esqueleto torácico sin lesiones traumáticas ni destructivas. Cambios degenerativos de columna dorsal.

Impresión:
Múltiples nódulos pulmonares inespecíficos, con algunas características sugerentes de linfonodos. Se sugiere controlar. Ateromatosis aorto coronaria.